Hallazgos: Árbol tráqueo-bronquial principal permeable. Traqueocele derecho de 14 mm. Bronquiectasias quísticas de distribución difusa en ambos campos pulmonares, más abundantes en el lóbulo inferior derecho. Lesión cavitaria de paredes lisas con calcificación adyacente, retráctil del lóbulo superior derecho, de aproximadamente 30 mm. Tenues densidades centrolobulillares difusas, algo más numerosas a derecha, compatibles con focos de bronquiolitis de probable etiología inflamatorio - infecciosa, o bien impactación mucosa. No se observa derrame pleural. Superficies pleurales lisas. Corazón de tamaño normal. Grandes vasos mediastínicos de trayecto y calibre normal. Dilatación de de la arteria bronquial derecha, la cual se origina en la aorta descendente, y se dirige al hilio derecho. No se observa linfonodos mediastínicos aumentados de tamaño. Ganglio de 8 mm en el hilio pulmonar derecho, posiblemente reactivo. Esqueleto torácico sin lesiones destructivas.
Impresión: Bronquiectasias quísticas bilaterales, de predominio a derecha. Focos difusos de bronquiolitis probablemente de etiología inflamatorio - infecciosa, lesión cavitaria retráctil del lóbulo superior derecho, entre otras posibilidades diagnósticas plantea infección por micobacterio atípico. Dilatación de arteria bronquial derechas.